Informe de TC de tórax

Hallazgos:
En el territorio vascular pulmonar no se observan defectos de llene que sugieran tromboembolismo. Aumento de calibre del tronco en arteria pulmonar, mide 32 mm. Aorta torácica de calibre conservado. Corazón aumentado de tamaño a expensas principalmente de las cavidades derechas. La relación ventrículo derecho- ventrículo izquierdo es mayor de 1. Reflujo en la vena cava y venas hepáticas. Linfonodos mediastínicos normales. En el parénquima pulmonar se observa opacidades en vidrio esmerilado en ambos pulmones de distribución centro lobulillar y algo más confluentes en las regiones superiores e inferiores de ambos pulmones. Escasas opacidades de relleno alveolar en las bases pulmonares. Algunos septos engrosados en las regiones apicales y engrosamiento bronquial. No se observa derrame pleural.

Impresión diagnóstica:
Examen negativo para tromboembolismo pulmonar. Signo de hipertensión pulmonar. Las opacidades pulmonares descritas plantean el diagnóstico diferencial entre un edema pulmonar y una embolia grasa en etapa inicial. Se sugiere controlar.